Antecedentes clínicos:
Obs aspiración, síndrome poliglandular. Se cuenta con exámenes previos.

Hallazgos:
Vía aérea central permeable. Moderado a severo derrame pleural bilateral, algo mayor a derecha, sin signos de organización. El derrame determina atelectasia prácticamente completa de los lóbulos inferiores y de las regiones posteriores de los lóbulos superiores. Engrosamiento septal liso pulmonar bilateral. No se observa focos de condensación. Algunos nódulos pulmonares con distribución centrolobulillar en el lóbulo medio. No se observa neumotórax. Aumento de calibre del tronco de la arteria pulmonar, mide 23 mm. Calcificaciones parietales aórticas. Corazón de tamaño normal. Leve derrame pericárdico. Calcificaciones coronarias. No se identifica adenopatías mediastínicas. Catéter subclavio derecho con extremo distal en vena cava superior. Signos de edema del tejido adiposo subcutáneo de la pared torácica. Persiste leve fractura por acuñamiento del cuerpo vertebral T5. No han aparecido otras lesiones traumáticas o infiltrativas.

Impresión:
Severo derrame pleural bilateral. Signos de congestión pulmonar. Dilatación del tronco de la arteria pulmonar. Leve derrame pericárdico. Ateromatosis aortocoronaria. Algunos signos de bronquiolitis en el lóbulo medio.